Hallazgos:
Árbol tráqueo-bronquial principal permeable. No se observa imágenes de condensaciones ni nódulos pulmonares sospechosos. Superficies pleurales y pericardio sin alteraciones. Corazón de tamaño normal. Grandes vasos mediastínicos de calibre y trayecto normales. No se observa linfonodos mediastínicos aumentados de tamaño. Esqueleto torácico sin lesiones.

Impresión diagnóstica:
Examen sin evidencias de diseminación torácica.